HALLAZGOS:
Artefacto de movimiento que limita la evaluación de las bases pulmonares. Tráquea y bronquios principales permeables. No se observa imágenes de condensación ni nódulos. Atelectasia lineales bibasales de predominio izquierdo. Opacidades reticulares subpleurales en lóbulos inferiores, de predominio basal, que pudiesen corresponder a áreas de hipoventilación o patrón reticular patológico menos probablemente. No se observa derrame pleural ni neumotórax. Corazón de tamaño normal. No se observa derrame pericárdico. Calcificación de la válvula aórtica y de las arterias coronarias. Grandes vasos mediastínicos de trayecto y calibre normal. Ateromatosis calcificada aórtica. No se identifican linfonodos mediastínicos aumentado de tamaño. Esqueleto torácico sin lesiones traumáticas ni de aspecto agresivo.

IMPRESIÓN:
Sin evidencia de diseminación torácica de primario conocido. Ateromatosis aórtica y coronaria.